Hallazgos: Árbol traqueo bronquial principal permeable. Pequeños focos de relleno alveolar, de distribución peribroncovascular en segmento superior de ambos lóbulos inferiores, asociado a la presencia de pequeñas opacidades centrolobulillares adyacentes. Nódulo subsólido de 5 mm en el segmento anterior del lóbulo superior izquierdo. Atelectasia subsegmentaria basal izquierda. Derrame pleural laminar basal izquierdo. Pericardio sin alteraciones. Corazón de tamaño normal. Grandes vasos mediastínicos de trayecto y calibre normales. Linfonodos mediastínicos discretamente aumentados en número sin los caracteres de adenopatías por criterio de tamaño. Adenopatías supraclaviculares derechas, de hasta 13 mm. Esqueleto torácico sin lesiones traumáticas ni infiltrativas evidentes.
Impresión diagnóstica: Signos de bronquiolitis en ambos lóbulos inferiores, posiblemente de origen inflamatorio - infeccioso. Nódulo subsólido pulmonar izquierdo, de naturaleza indeterminada. Derrame pleural izquierdo laminar. Adenopatías supraclaviculares derechas.